TC DE TÓRAX

HALLAZGOS:
Vía aérea principal permeable, con algunos fenómenos de impactación mucosa de la vía aérea periférica. Enfisema paraseptal y centrolobulillar bilateral leve. Opacidades reticulares pulmonares bilaterales de predominio periférico, asociadas a bronquiectasias y bronquiolectasias por tracción, mayores en los lóbulos inferiores. Pequeños focos de panalización en los segmentos posteriores de los lóbulos inferiores. Algunos focos de atrapamiento aéreo periféricos bilaterales. Nódulo pulmonar sólido de 4 mm en segmento apical del lóbulo superior derecho. Nódulo pulmonar sólido de 8 mm en segmento basal lateral del lóbulo inferior izquierdo. Nódulos pulmonares bilaterales de hasta 4 mm en segmento apicoposterior del lóbulo superior izquierdo. Opacidad nodular periférica alargada de 11 mm en segmento basal lateral del lóbulo inferior derecho. No se observa derrame pleural ni neumotórax. Grandes vasos mediastínicos de calibre conservado, con placas de ateroma parietales aórticas calcificadas. Corazón de tamaño normal. Calcificaciones en el plano valvular aórtico. Linfonodos mediastínicos e hiliares menores de 10 mm. Imagen focal renal derecha hipodensa de aproximadamente 14 mm, posiblemente quística. Pequeña hernia hiatal por deslizamiento.

IMPRESIÓN:
Enfermedad pulmonar difusa, con elementos de fibrosis. Enfisema pulmonar. Ateromatosis cálcica aórtica. Nódulos pulmonares bilaterales y opacidad nodular focal derecha de naturaleza indeterminada.